Tomografía computada de tórax

Hallazgos:
Vía aérea principal permeable con escasas secreciones traqueales. Múltiples focos nodulares de distintos tamaños, en ambos lóbulos inferiores y en lóbulo medio, de predominio periféricos y peribroncovasculares, con densidad grasa, sin cambios significativos respecto a estudio previo. Densidades lineales de aspecto cicatricial en el lóbulo superior derecho, asociadas a placas pleurales calcificadas adyacentes. También se observa pequeñas placas pleurales calcificadas en la cúpula frénica derecha. Leve enfisema pulmonar paraseptal y centrolobulillar de predominio en lóbulos superiores. Bronquiectasias cilíndricas en ambas bases mayor a derecha. Corazón de tamaño conservado. Pericardio sin alteraciones. Ateromatosis coronaria. Grandes vasos mediastínicos de calibre y trayecto normal. Extensa ateromatosis calcificada de aorta y vasos supraaórticos. No se identifican linfonodos mediastínicos mayores de 10 mm. Discreta dilatación esofágica, con contenido liquido en su lumen. Esqueleto torácico sin lesiones agresivas. Signos de fractura antigua del sexto y séptimo arco costal posterior derecho. Osteocondrosis y espondilosis dorsal.

Impresión:
Hallazgos compatibles con neumonia lipoidea. Leve enfisema pulmonar. Engrosamiento pleural con placas calcificadas a derecha ¿TBC? ¿exposición a asbesto?. Ateromatosis coronaria, aórtica y de vasos supraaórticos.